INFORME DE TC DE TÓRAX
HALLAZGOS: Árbol traqueo - bronquial principal permeable. Grandes vasos mediastínicos de trayecto normal. Leve dilatación del tronco de la arteria pulmonar, mide hasta 30 mm. a nivel de su bifurcación. Masa pulmonar en segmento basal anterior del LID, mide en este control 2,2 x 0,9 cm en sus diámetros mayores, persistiendo mínimo contacto con la superficie pleural, nódulo satélite de 13,5 x 7 mm, ambos sin variación significativa en comparación a examen previo. Nódulo espiculado apical derecho parcialmente calcificado y nódulo lingular superior sin cambios. Nódulos calcificados en segmento apico posterior del lóbulo superior izquierdo, sin cambios. No se observa derrame pleural ni neumotórax. Linfonodos mediastínicos menores de 10 mm. de diámetro menor. Corazón de tamaño normal. Mastectomía izquierda.
IMPRESIÓN: Masa pulmonar derecha, sin variación significativa en comparación a examen previo. Leve dilatación del tronco de la arteria pulmonar.